Hallazgos:
Vía aérea principal permeable, con algunas secreciones en la tráquea y bronquio fuente izquierdo. Tubo traqueal a 46 mm de la carina. Leve disminución de la condensación y atelectasia del lóbulo inferior derecho. Ha aumentado el compromiso atelectásico del lóbulo inferior izquierdo. Ha aparecido derrame pleural bilateral leve, algo mayor a izquierda. Estructuras del mediastino sin cambios. Sonda enteral avanzada a abdomen. Fracturas costales anteriores derechas con signos de consolidación en evolución. Resto sin cambios significativos.